TC de tórax
Hallazgos: Defecto de llene en arterias para los segmentos posterior y lateral del lóbulo inferior derecho. El tronco de la arteria pulmonar mide 33 mm. La relación VD-VI es mayor de 1. Pericardio normal. Aorta de calibre conservado. Linfonodos mediastínicos e hiliares aumentados levemente de tamaño. Tráquea y bronquios permeables. Enfisema pulmonar, centrolobulillar y paraseptal en las regiones superiores. Extenso compromiso intersticial caracterizado por áreas e panalización de distribución difusa en ambos pulmones, de predominio en las bases pulmonares, asociado a aumento de densidad en vidrio esmerilado y retículo intralobulillar. Interfases irregulares y opacidades lineales subpleurales. No se observan nódulos pulmonares.
Impresión: Tromboembolismo pulmonar segmentario en el lóbulo inferior derecho. Enfisema pulmonar. Signos de enfermedad pulmonar intersticial con extensa fibrosis. Los focos en vidrio esmerilado pueden estar en el contexto de una exacerbación de su fibrosis o una infección sobreagregada. Hallazgos de sobrecarga ventricular derecha e hipertensión pulmonar. /addendum 9/22/2011 Addendum escrito por: Addendum: Se reevalúan en consenso imágenes de adquisición en fase tardía de angioTAC, el defecto de llene de las ramas segmentarias basales posterior y lateral del lóbulo inferior derecho impresionan como artefactos de flujo y no como secundario a tromboembolismo.